HALLAZGOS: Árbol tráqueo-bronquial principal permeable. Grandes vasos mediastínicos de trayecto y calibre normal. Persisten los nódulos pulmonares de distintos tamaños. La mayoría han disminuido de tamaño y al menos tres han desaparecido. Ninguno ha aumentado de tamaño. No se observa derrame pleural. No se observa linfonodos mediastínicos aumentados de tamaño. Corazón de tamaño normal.
IMPRESIÓN DIAGNÓSTICA: Pequeños nódulos pulmonares compatibles con metástasis, la mayoría de menor tamaño.